Descripción de hallazgos: Proceso infiltrativo de aspecto neoplásico que compromete el lobulo inferior derecho casi completamente, que abomba la cisura con extensión a hilio derecho, la periferia del bronquio principal derecho hasta la carina y hacia la región mediastínica subcarinal y pretraqueal derecha superior e inferior. Focos de relleno alveolar en el lóbulo superior derecho, uno de ellos de morfología fusiforme con centro hipodenso. Adenopatía mediastínicas paratraqueales, prevasculares, paraaórticas, subaórticas. Adenopatías hiliares bilaterales. No impresiona existir compromiso de pared torácica. Leve derrame pleural derecho. Grandes vasos mediastínicos de trayecto y calibre normal. Calcificaciones parietales aorticas. Enfisema centrolobulillar de predominio en lóbulos superiores. Masa hipodensa de 30 mm, parcialmente definida, en glándula suprarrenal izquierda
Impresión: Masa pulmonar derecha de aspecto neoplásico, con extensión hiliar, a mediastino ipsilateral y región subcarinal. Adenopatías mediastínicas e hiliares bilaterales. Derrame pleural derecho. Masa suprarrenal izquierda, compatible con implante secundario.